Informe de TC de tórax

Hallazgos:
Tráquea y bronquios principales permeables. Se ha retirado el tubo traqueal. Dos sondas enterales, con extremo distal en duodeno. Derrame pleural izquierdo sin cambios con respecto a examen previo. Atelectasia pasiva en áreas declive de ambos lóbulos inferiores, mayor a izquierda, sin cambios. Se observa un defecto de llene que ocupa parcialmente el lumen de la arteria interlobar derecha , se insinúa a la rama segmentaria superior. Tronco de la arteria pulmonar de 2,7 mm de diámetro. Relación del diámetro VD/VI menor a uno. Linfonodo prevascular sin cambios con respecto a examen previo.

Impresión:
Tromboembolismo pulmonar derecho sin signos de sobrecarga ventricular derecha. Derrame pleural izquierdo estable.